TC de tórax

Hallazgos:
Arbol traqueo bronquial permeable. Nódulo de 3 mm en el segmento ápico posterior del lóbulo superior izquierdo y nódulo de 4 mm en el segmento antero medial del lóbulo inferior derecho, sin cambios con respecto a examen previo. No se observan nuevos nódulos ni focos de condensación. Linfonodos mediastínicos de tamaño conservado. Grandes vasos mediastínicos permeables, de calibre normal. Algunas calcificaciones en cayado aórtico. Corazón de tamaño conservado. Incidentalmente, se observa un nódulo tiroídeo izquierdo, sin cambios con respecto a examen previo.

Impresión diagnóstica:
Control de nódulos pulmononares izquierdos, de aspecto estable con respecto a examen previo.